Hallazgos:
Arbol traqueo-bronquial principal permeable. Pulmones adecuadamente insuflados. No se observan nódulos mayores a 5 mm ni focos de condensación. Opacidad triangular superior del lóbulo medio permanece sin cambios respecto de estudio previo. Superficies pleurales sin alteraciones. Corazón de tamaño normal. Pericardio sin alteraciones. Grandes vasos mediastínicos de trayecto y calibre conservados. No se identifican linfonodos mediastínicos aumentados de tamaño. Reservorio de quimioterapia subcutáneo izquierdo alto, con extremo distal en la vena cava superior. Esqueleto torácico sin alteraciones.

Impresión:
Examen sin evidencias de diseminación intratorácica de su patología de base.